TC DE TÓRAX
DESCRIPCIÓN DE HALLAZGOS: Se logra adecuado contraste a nivel de la aorta. Completa remisión de la imagen de hematoma intramural, persistiendo solo imagen de pseudoaneurisma de reentrada parcialmente trombosado en aorta descendente proximal a 3 cms de la emergencia de la arteria subclavia izquierda, de 10 mm de profundidad y 17 mm de ancho. Las medidas de la aorta son: Raíz Anillo: 26 mm, Porción sinusal: 35 mm, Unión sinotubular: 29 mm Aorta ascendente: 32 mm, Arco: 28 mm Istomo: 30 mm Aorta descendente proximal: 43 mm Aorta descendente media: 26 mm. Aorta descendente supradiafragmática: 27 mm Placas de ateroma calcificadas en aorta, vasos supraaórticos y arterias coronarias. Arteria pulmonar a nivel de la bifurcación de calibre normal, sin evidencia de trombos en sus ramas principales. Cámaras cardiacas de tamaño normal, sin desviación de septo y con relación VD/VI menor a 1. No se observa derrame pericárdico. Árbol tráqueo-bronquial principal permeable. Enfisema paraseptal y centrolobulillar leve. No se observa derrame pleural. No se observa linfonodos mediastínicos aumentados de tamaño. Linfonodo paraaórtico inferior izquierdo prominente.
IMPRESIÓN: Control de hematoma intramural antiguo tipo B, con formación de pseudoaneurisma de reentrada en aorta descendente proximal. Ateromatosis aórtica, en vasos arteriales supraaórticos y coronarias. Enfisema leve.